Informe de TC de tórax
Hallazgos: Tráquea y bronquios principales permeables. Múltiples nódulos pulmonares de menos de 5 mm en ambos campos que no han variado en número o tamaño con respecto a control previo. No observo adenopatías mediastínicas. Corazón y vasos del mediastino de calibre y trayecto normales. No observo derrame ni engrosamiento del peri cardio. Superficies pleurales normales. No se demostró lesiones óseas sospechosas.
Impresión: Nódulos pulmonares, de aspecto indeterminado, estables.